INFORME DE TC DE TÓRAX
HALLAZGOS: Árbol traqueo-bronquial principal permeable. Imagen de partes blandas con burbujas compatibles con secreciones en la tráquea, sobre el arco aórtico. Opacidades lineales bilaterales compatibles con atelectasias subsegmentarias de predominio bibasal. Superficies pleurales sin alteraciones. Corazón de tamaño normal. Leve derrame pericárdico. Grandes vasos mediastínicos de trayecto y calibre normales. No se observan linfonodos mediastínicos aumentados de tamaño. Esqueleto torácico sin lesiones. Incidentalmente se identifican defectos de llene del árbol arterial pulmonar, compatibles con trombos de aspecto agudo que comprometen las ramas para el segmento apical y basal posterior del lóbulo inferior derecho.
IMPRESIÓN: Tromboembolismo pulmonar agudo segmentario del lóbulo inferior derecho, sin signos de sobrecarga ventricular. Atelectasias subsegmentarias bilaterales de predominio bibasal. Leve derrame pericárdico.